TC de tórax

Hallazgos:
Árbol traqueo bronquial principal permeable. Nódulo pulmonar de 5 mm no calcificado en el segmento posterior del lóbulo superior derecho. Nódulo densamente calcificado, de 5 mm en segmento lateral del lóbulo medio. Fino y tenue patrón de compromiso pulmonar difuso periférico de predominio en lóbulos inferiores. No observo adenopatías mediastínicas. Moderada ateromatosis aórtica y de las arterias coronarias. Corazón de tamaño normal. Mínimo derrame pleural derecho.

Impresión diagnóstica:
Nódulo pulmonar de aspecto tomográfico indeterminado en el lóbulo superior derecho. Ateromatosis aorto-coronaria. Discreto compromiso pulmonar intersticial, inespecifico.